TC de tórax

Hallazgos:
Tromboembolismo pulmonar, hemicolectomía derecha. Se cuenta con tomografía computada de tórax del 14 de agosto de 2019. Hallazgos. Adecuado contraste de la arteria pulmonar y sus ramas, no se observa defectos de llene sugerentes de trombos. Tronco arterial pulmonar de calibre normal. Corazón de tamaño conservado, no se observa derrame pericárdico. Calcificaciones coronarias. Aorta torácica permeable y de calibre normal. Placas de ateroma no calcificadas parietales aórticas y en el origen de los troncos supraaórticos. Líquido pleural laminar bilateral. No se observaron adenopatías. Vía aérea principal permeable. Leve engrosamiento difuso de las paredes bronquiales. Bandas atelectásicas bibasales. No se observa focos de condensación ni nódulos pulmonares. Lesión hipodensa de márgenes escleróticos bien delimitada en el tercer arco costal anterior derecho, de aspecto no agresivo. Se ha retirado la sonda enteral.

Impresión diagnóstica:
Sin evidencia de tromboembolismo pulmonar. Derrame pleural laminar bilateral.